TC de tórax

Hallazgos:
Vía aérea principal permeable. Engrosamiento difuso de las paredes bronquiales. Traqueostomía, con extremo distal a 56 mm de la carina. No se observa focos de condensación. Pequeño nódulo poligonal adyacente a la cisura menor, con aspecto de linfonodo intrapulmonar. No se observa nódulos de carácter sospechoso. Bandas atelectásicas bibasales. Leve enfisema pulmonar paraseptal. No se observa derrame pleural ni engrosamientos pleurales. Grandes vasos mediastínicos permeables y de calibre conservado. Corazón de tamaño normal, no se observa derrame pericárdico. Hernia hiatal por deslizamiento, con fondo gástrico ascendido al tórax. No se observa adenopatías mediastínicas, hiliares ni axilares. Enfisema de partes blandas cervical inferior, que se extienden al mediastino superior. No se observa lesiones óseas infiltrativas.

Impresión:
Enfisema de partes blandas cervical inferior y leve neumomediastino. Hernia hiatal. Leve enfisema pulmonar.